Informe de TC de tórax

Hallazgos:
Tráquea y bronquios permeables. Engrosamiento bronquial bilateral y secreciones bronquiales en el lóbulo inferior derecho. Numerosos nódulos centrolobulillares agrupados o con morfología de árbol en brote en el lóbulo superior y lóbulo inferior derecho. Bandas atelectásicas y escasos imágenes de relleno alveolar peribronquial en el segmento basal posterior derecho. Banda atelectásicas subsegmentarias basales izquierdas y escasas opacidades nodulares peribronquiales. Pequeños nódulos subpleurales en las regiones superiores. No se identifican nódulos sospechosos. No se observa derrame pleural. Aorta torácica y arteria pulmonar de calibre conservado. Placas de calcio en la pared aórtica y arterias coronarias. Corazón de tamaño normal. Leve cantidad de líquido pericárdico. Linfonodos mediastínicos aumentados de tamaño y con calcificaciones gruesas en su espesor. Nódulo tiroideo izquierdo de 16 mm. Estructura ósea sin lesiones destructivas o infiltrativas.

Impresión:
Hallazgos compatibles con bronquiolitis infecciosa derecha con escasas opacidades de relleno alveolar peribronquiales. Pequeños nódulos subpleurales y ganglios mediastínicos aumentados de tamaño con calcificaciones que plantean la posibilidad de exposición a sílice. Aterosclerosis aórtica y coronaria.